TC DE TÓRAX

DESCRIPCIÓN DE HALLAZGOS:
El examen muestra engrosamiento parietal aórtico circunferencial, con similar extensión que en estudio previo, comprometiendo desde la raíz aórtica hasta la aorta descendente y extendiéndose a los segmentos proximales de los troncos supraaórticos, especialmente de la arteria subclavia izquierda y al segmento proximal de las arterias coronarias derecha e izquierda, con mínimo aumento de densidad del tejido adiposo circundante. Placas ateromatosas parcialmente calcificadas en todas las porciones de la aorta torácica, arterias coronarias y subclavia izquierda. Algunas placas hipodensas de la aorta descendente torácica se encuentran ulceradas, sin cambios respecto a estudio previo. Tronco de la arteria pulmonar de 26 mm de diámetro. Corazón de tamaño aumentado por crecimiento de la aurícula izquierda. Prótesis valvular aórtica. Linfonodos mediastínicos de tamaño normal. Superficies pleurales y pericardio sin alteraciones y sin derrame. Árbol traqueo-bronquial principal permeable. Persisten opacidades en vidrio esmerilado en el segmento superior del LID y basal lateral del LII y pequeño focos de condensación periférico en el lóbulo inferior derecho, sin variaciones significativas. Resto sin cambios significativos.

IMPRESIÓN:
Hallazgos compatibles con extensa aortitis, con extensión a troncos supraaórticos y origen de las arterias coronarias, según lo descrito, posiblemente arteritis de células gigantes.